Tomografía computada de tórax
Hallazgos: Tráquea y bronquios permeables. Al comparar con estudio anterior han disminuido las opacidades de relleno alveolar y en vidrio esmerilado peribronquial visible. Moderado derrame pleural bilateral simétrico. Ha aumentado levemente la condensación en ambos lóbulos inferiores asociado al derrame. Grandes vasos de trayecto normal. Leve aumento de calibre del tronco de la arteria pulmonar, mide 32 mm. Corazón de tamaño normal. Leve cantidad de líquido pericárdico. Dilatación esofágica. Linfonodos mediastínicos aumentados de tamaño, sin variación significativa.
Impresión: Disminución de las opacidades pulmonares al comparar con estudio anterior. Derrame pleural bilateral. Aumento de calibre del tronco de la arteria pulmonar sugerente de hipertensión pulmonar. Adenopatías mediastínicas, posiblemente reactivas.